TC de tórax
Descripción de hallazgos: Derrame pleural encapsulado a izquierda en el tercio superior y cara anterior, con extensión laminar hacia la base. Las hojas pleurales se observan discretamente engrosadas y realzan con el medio de contraste a ese nivel. En el quinto espacio intercostal izquierdo se observa una imagen focal densa que pudiera corresponder a extravasación del medio de contraste desde la arteria intercostal. El lóbulo inferior izquierdo se observa disminuido de volumen. La masa del lóbulo inferior izquierdo ha aumentado de tamaño en relación a tomografía computada previa. Actualmente, mide 4,8 cm de diámetro en el eje mayor. También se observan algunas lesiones nodulares periféricas, la mayor de ellas de 2 cm de diámetro, las que no eran visibles en examen previo. Aumento de grosor del l intersticio peribroncovascular en mayor grado a lo visible en examen previo. Este engrosamiento compromete particularmente la arteria interlobar izquierda la cual se observa disminuida de calibre alcanzando un diámetro de aproximadamente 4 mm. La vena pulmonar inferior izquierda se observa invadida por la lesión tumoral. Aumento de tamaño de las adenopatías hiliares contralaterales (la mayor medía 0,7 cm y actualmente mide 1,5 cm). En el lóbulo superior izquierdo se observa aumento de grosor del intersticio axial y periférico. Cámaras cardiacas de tamaño normal. No se observa derrame pericárdico. No se observa linfonodos mediastínicos aumentados de tamaño. Numerosas lesiones blásticas en cuerpos vertebrales y esternón sin variaciones con respecto a exámenes previos.
Impresión: Aumento de tamaño de la lesión del lóbulo inferior izquierdo y de las adenopatías hiliares bilaterales . Signos de linfangitis carcinomatosa en ambos pulmones.